Antecedentes: Neoplasia retroperitoneal.
Descripción de hallazgos: Tráquea y bronquios permeables. No se identifican focos de condensación ni nódulos mayores de 3 mm. Superficies pleurales normales. Aorta torácica y arteria pulmonar de calibre conservado. Corazón de tamaño normal. Linfonodos hiliares y mediastínicas sin alteraciones. Estructura ósea sin lesiones destructivas o infiltrativas.
Impresión diagnóstica: Examen sin hallazgos sugerentes de diseminación en el tórax.